INFORME DE TC DE TÓRAX

HALLAZGOS:
Vía aérea principal de calibre normal, permeable. Bandas atelectásicas subsegmentarias basales bilaterales. No se observan focos de condensación ni nódulos sospechosos. Se ha resuelto casi completamente el derrame pleural derecho. Aorta torácica y arteria pulmonar de calibre conservado. Corazón de tamaño normal. No se observan adenopatías hiliares o mediastínicas. Estructura ósea sin lesiones.

IMPRESIÓN:
Disminución del derrame pleural derecho. Atelectasia bibasales.